HALLAZGOS:
Se observa una masa de densidad de partes blandas que rodea al cuerpo del esternón, que se extiende hacia anterior hasta el plano subcutáneo y hacia posterior hacia el mediastino anterior y mide 62 x 61 mm. no tiene plano de clivaje con el músculo pectoral mayor derecho, y rodea a los vasos mamarios internos derechos. No se evidencia compromiso de la cortical ósea. También se observa dos masas paravertebrales, a izquierda a nivel del cayado aórtico, de 37 x 27 mm y derecha, a nivel de la desembocadura de la vena pulmonar inferior derecha, de 17 x 23 mm. sin compromiso de la cortical subyacente. En relación a séptima costilla derecha, en su aspecto póstero lateral se observa una masa de partes blandas de 4 cm, asociada a una fractura parcialmente consolidada. Árbol traqueo bronquial principal permeable. Múltiples nódulos pulmonares, los de mayor tamaño se ubican a derecha en el lóbulo medio de 7 mm. y es poliédrico, en el segmento superior del lóbulo inferior, de 7 mm, en el segmento lateral del lóbulo inferior, de 8 mm y en los segmentos anterior y medial del lóbulo inferior de 7 y 4 mm respectivamente. A izquierda se identifican al menos dos nódulos de 4 mm en los segmento antero medial del lóbulo inferior y apico posterior del lóbulo superior. Fino reticulado en el aspecto posterior de ambos campos pulmonares inespecifico. Corazón de tamaño normal. Aorta de trayecto y calibre habitual con algunas placas de ateroma cálcico. Ateromatosis cálcica de arterias coronarias.

IMPRESIÓN:
Masas de partes blandas paraesternal, paravertebral y en relación a costilla derecha, esta ultima asociada a una fractura. Nódulos pulmonares bilaterales subcentimétricos, de carácter inespecífico.